Informe de TC de tórax

Hallazgos:
Arbol traqueo bronquial principal permeable. Parénquima pulmonar sin condensaciones, con algunos nódulos calcificados de hasta 2 mm de diámetro. Superficies pleurales y pericardio sin alteraciones. Corazón de tamaño normal. Grandes vasos mediastínicos de calibre y trayecto conservados. El tronco de la arteria pulmonar, mide 26 mm, no se observan defectos de llene, sugerentes de trombos en sus ramas. La aorta ascendente mide 28 mm y la descendente 20 mm de diámetro respectivamente. No se observan adenopatías mediastínicas aumentadas de tamaño. No se observa derrame pleural ni neumotórax. Signos de espondilosis de la columna dorsal.

Impresión:
Examen sin evidencias de diseminación torácica de su enfermedad de base.